TC de tórax
Hallazgos: Árbol traqueo-bronquial permeable. Cambios quirúrgicos de pared torácica derecha con placas y tornillos en la quinta, sexta y séptima costilla derecha. No se observan nuevas lesiones traumáticas ni infiltrativas. Bula que mide aproximadamente 15 mm, ubicado en el segmento apico-posterior del lóbulo superior izquierdo. No se observan imágenes de condensación. No se observan nódulos pulmonares mayores de 4 mm Atelectasias subsegmentarias basales posteriores. Pleuras derechas con cambios postquirúrgicos, bandas parenquimatosas de aspecto residual. Sin signos de neumotórax. Corazón de tamaño levemente aumentado. Superficie pericardio sin alteraciones. Aorta ascendente de calibre aumentado (44 mm). Restos de los grandes vasos mediastínicos de calibre y trayecto normal. Ateromatosis de las paredes aórticas y arterias coronarias. No se observan linfonodos mayores de 10 mm. Pequeña hernia hiatal. Espondilosis dorsal.
Impresión diagnóstica: Cambios quirúrgicos en la pared torácica derecha. No se observan nuevas lesiones traumáticas ni infiltrativas respecto a exámenes previos. Dilatación de aorta ascendente. Atelectasias subsegmentarias bibasales.